Tomografía computada de tórax
Hallazgos: Árbol tráqueo bronquial principal permeable. No se observan imágenes de condensación. No se observa derrame pleural. Grandes vasos mediastínicos de calibre normal. Corazón de tamaño normal. No se observa derrame pericárdico. Linfonodos mediastínicos de tamaño normal. Imágenes focales hepáticas hipodensas, la mayor a derecha de 9 mm, posiblemente quísticas.
Impresión diagnóstica: Examen sin hallazgos significativos.